TC de tórax
Descripción de hallazgos: Tráquea y bronquios permeables. Los nódulos pulmonares descritos en estudio anterior no presentan cambios, el mayor de ellos se ubica en la base del hemitórax izquierdo, adyacente a la superficie diafragmática, mide 6 mm. No se observan focos de condensación. Superficies pleurales normales. Grandes vasos del mediastino de trayecto y calibre conservado. Calcificación en arterias coronarias. Corazón de tamaño normal. Pericardio sin alteraciones. Linfonodos hiliares y mediastínicos de tamaño normal. Quistes hepáticos.
Impresión diagnóstica: Nódulos pulmonares sin cambios según informe de tomografías previas desde el año 2012. Arteriosclerosis de arterias coronarias.